Hallazgos:
Vía aérea principal permeable. Focos de vidrio esmerilado parcheados peribroncovasculares y periféricos en lóbulos superiores y en lóbulo medio, en este último con leve patrón en "empedrado". Pequeñas áreas de condensación en el lóbulo superior izquierdo. Bandas parenquimatosas en los lóbulos inferiores y lóbulo superior derecho. Leve engrosamiento septal liso en los lóbulos superiores. Leve derrame pleural a derecha y laminar a izquierda. Catéter central periférico derecho con extremo distal en unión cavo atrial superior. Grandes vasos mediastínicos de calibre conservado. Calcificación en la raíz aórtica. Corazón de tamaño normal. Calcificación en el anillo mitral, no se observa derrame pericárdico. Linfonodo paracardíaco derecho de 10 mm Malformación vascular conocida en la partes blandas profundas de la región axilar y pared torácica lateral izquierdas. Sin cambios significativos los signos de espondilodiscitis dorsal media, leve mayor esclerosis en los cuerpos vertebrales comprometidos, tampoco cambios en los acuñamientos lumbares y en las secuelas de fracturas costales y esternal. Aerobilia. Calcificación de 5 mm en el seno renal izquierdo, sin hidronefrosis.

Impresión:
Hallazgos compatibles con neumonía multifocal, con patrón altamente sugerente de Covid 19. Leve derrame pleural bilateral. Adenopatía paracardíaca derecha. Nefrolitiasis izquierda no obstructiva.